Hallazgos: Adecuada opacificación de la arteria pulmonar y sus ramas. No se identifica defectos de llene en el árbol arterial pulmonar compatible con trombos. Tronco de la arteria pulmonar de calibre normal. Cámaras cardíacas de tamaño conservado con relación VD/ VI menor a 1. Grandes vasos mediastínicos de trayecto y calibre normales. No se observa adenopatías mediastínicas. Superficies pleurales y pericardio sin alteraciones. Árbol traqueo-bronquial principal permeable. Pulmones sin imágenes de condensación ni nódulos sospechosos. Esqueleto torácico sin lesiones traumáticas ni destructivas.
Impresión: Examen sin evidencia de tromboembolismo pulmonar.